Tomografía computada de tórax

Antecedentes: Control HCC. Nódulos Pulmonares. Cuenta con estudios previos, última tomografía del 19-5-20. Hallazgos Árbol traqueo bronquial principal permeable. Densidades micronodulares apicales en el LSD y anteriores en el LSI sin cambios. Trazas de enfisema centrolobulillar en el LSI. Banda parenquimatosa y leve dilatación bronquiolar en el segmento superior del lóbulo inferior derecho. Nódulo subsólido de 4 mm (imagen 171) en segmento superior del lóbulo inferior izquierdo, estable. Superficies pleurales y pericardio sin alteraciones. Corazón de tamaño normal. Grandes vasos mediastínicos de calibres y trayectos normales. No se observan linfonodos hiliares ni mediastínicos aumentados de tamaño. Patología degenerativa de columna dorso lumbar. Acunamiento de cuerpo vertebral de T11. No se observan lesiones óseas destructivas. Fracturada con signos de consolidación en evolución del tercio medio del cuerpo esternal y secuelas de fracturas costales anteriores a izquierda. Clips en mama derecha.

Impresión:
Nódulo pulmonar en lóbulo inferior izquierdo y micronódulos de lóbulos superiores, estables. Fractura por acuñamiento del cuerpo vertebral T11 antigua y fractura esternal en evolución.